TC de tórax

Antecedentes:
Artritis reumatoide. Obs enfermedad pulmonar difusa.

Descripción de hallazgos:
Tráquea y bronquios permeables, de calibre conservado. Parénquima pulmonar sin focos de condensación. Escasas imágenes de enfisema pulmonar. Banda atelectásica basales bilaterales. Tenue aumento de atenuación en vidrio esmerilado basal bilateral asociado a discreto reticulado. No se observan focos de condensación, bronquiectasias por tracción con panalización. Pequeño nódulo de 3 mm en la língula (imagen 85). Superficies pleurales normales, sin derrame. Aorta torácica de trayecto y calibre normal. Placas de calcio en el cayado y aorta descendente. Calcificaciones en arterias coronarias. Corazón de tamaño normal. No se observan linfonodos hiliares o mediastínicos aumentados de tamaño. No se identifican lesiones óseas.

Impresión:
Bandas atelectásicas basales. Tenue aumento atenuación en vidrio esmerilado basal bilateral que puede estar en contexto de enfermedad intersticial inicial. Pequeño nódulo pulmonar izquierdo de naturaleza indeterminada.